Tomografía computada de tórax

Hallazgos:
Árbol tráqueo-bronquial principal permeable. Condensación en segmento posterior del lóbulo superior derecho con broncograma aéreo asociado a dos nódulos satélites de 10 y 5 mm y pequeñas opacidades nodulares centrolobulillares. En relación a la condensación hay dos pequeñas calcificaciones. Esta lesión contacta con la superficie pleural, la cual se observa engrosada. Leve a moderado derrame pleural derecho e intracisural asociado a pleura parietal hipercaptante y atelectasia de los segmentos basales del lóbulo inferior derecho. Bandas lineales de aspecto atelectásico en lóbulo medio. Grandes vasos mediastínicos de trayecto y calibre normal. Linfonodos mediastínicos normales. Linfonodos hiliares derechos y paracardiacos levemente aumentados de tamaño. Corazón de tamaño normal. Monorreno izquierdo.

Impresión:
Condensación en el lóbulo superior derecho asociado a leve a moderado derrame pleural de aspecto inflamatorio-infeccioso, en cuya etiología cabe mencionar una TBC activa. Monorreno izquierdo.